Tomografía computada de tórax
Hallazgos: Tráquea y bronquios permeables, de calibre conservado. Nódulos pulmonares en bilateral de distintos tamaños compatibles con metástasis. A derecha, mayor de ellos ubicado en el lóbulo superior derecho, mide 9 mm (imagen 169). A izquierda en nódulo de mayor tamaño cervical el lóbulo superior izquierdo mide 8 mm (imagen 58). Sin enfermedad pulmonar intersticial caracterizado por densidades lineales e interfases irregulares de predominio periférico, mayor de las bases, asociado alguna bronquiectasia por tracción. No se observa panalización ni signos de atrapamiento aéreo. No se observan focos de condensación. Quiste del espacio aéreo de 13 mm, en el lóbulo inferior derecho y otro de 12 mm en este mismo lóbulo. Superficies pleurales normales, sin derrame. Grandes vasos del mediastino de trayecto y calibre normal. Placas de ateroma en la pared aórtica y en arterias coronarias. Corazón de tamaño normal. Electrodos marcapasos con extremos en aurícula y VD. No se observan linfonodos hiliares o mediastínicos aumentados de tamaño. No se identifican lesiones óseas.
Impresión: Nódulos pulmonares bilaterales compatibles con metástasis. Signos de enfermedad pulmonar intersticial con algunos elementos de fibrosis. Aterosclerosis aórtica y coronaria.